Tomografía computada de tórax

Descripción de hallazgos:
Tronco de la arteria pulmonar de calibre normal. No se observan defectos de llene sugerentes de trombo hasta ramas segmentarias. Aorta de trayecto y calibre normales. No se identifica desgarro medio intimal, ni imágenes de hematoma intramural. Bandas atelectásicas en ambos lóbulos inferiores y língula y pequeño foco de condensación en el LII. No se observa derrame pleural. Corazón de tamaño normal. Pericardio fino.

Impresión:
Sin evidencia de tromboembolismo pulmonar ni sindrome aortico agudo.